DESCRIPCIÓN DE HALLAZGOS:
Tráquea y grandes bronquios permeables, de calibre normal. Pulmones adecuadamente insuflados, sin imagen de condensación ni nódulos. Superficies pleurales, pericardio sin alteraciones. No observo adenopatías hiliares ni mediastínicas. Corazón, y grandes vasos del mediastino de calibre y configuración normales. En el esqueleto torácico, no se demostró lesiones destructivas.

IMPRESIÓN:
Sin evidencia de diseminación torácica.